Hallazgos:
Flap de disección aórtico que se origina inmediatamente distal al origen de la arteria subclavia izquierda y se extiende hasta la aorta infrarrenal, con un falso lumen que alcanza los 18 mm de diámetro, sin evidencia de trombos en su interior. Arterias bronquiales impresionan emerger del lumen verdadero, al igual que tronco celíaco, AMS y renales. Algunas arterias intercostales bilaterales emergen desde el lumen falso. Impresiona existir pequeño punto de reentrada a la altura del cuerpo vertebral T6. No se identifican formaciones aneurismáticas ni hematomas. Algunas placas ateromatosas calcificadas en su pared. Tronco de la arteria pulmonar de calibre normal, mide 24 mm de diámetro a nivel de la bifurcación. Corazón de tamaño normal. No se observa derrame pericárdico. Superficies pleurales sin alteraciones. Árbol bronquial principal permeable. No se observan imágenes de condensación ni nódulos sospechosos. Nódulo de 12 mm adherido a la cisura mayor, de morfología poligonal, con características de linfonodo intrapulmonar. No se observan linfonodos mediastínicos ni hiliares aumentados de tamaño. Esqueleto torácico sin lesión de aspecto agresivo.

Impresión diagnóstica:
Disección de aórtica Stanford B, con lumen falso permeable y pequeño punto de reentrada a nivel de T6. Ateromatosis aórtica.